TOMOGRAFÍA COMPUTADA DE TÓRAX
DESCRIPCIÓN DE HALLAZGOS: Traquea y bronquios principales permeables. No hay nódulos o masas pulmonares. Mínimo enfisema caracterizado por pequeñas bulas bilaterales. No se demostró adenopatías mediastínicas, ni supraclaviculares. Corazón aumentado de tamaño, con infarto se observa adelgazamiento antero- septo-apical. Imagen de un Stent en arteria descendente anterior. No hay derrame pericárdico. Esófago torácico de características normales. No se demostró lesiones óseas sospechosas.
IMPRESIÓN: Sin evidencia de diseminación torácica. Cardiopatía coronaria, infarto en etapa de secuela antero septo apical.